Informe de TC de tórax
Hallazgos: Árbol traqueo-bronquial principal permeable. Pulmones adecuadamente insuflados, no se observa imágenes de condensación. Nódulo de 4 mm en segmento anteromedial del lóbulo inferior izquierdo y nódulo de 2 mm en segmento anterior del lóbulo superior derecho, sin cambios respecto a examen previo. No han aparecido otros nódulos. Superficies pleurales y pericardio sin alteraciones. Corazón de tamaño normal. Grandes vasos mediastínicos de trayecto y calibre normales. No se observan linfonodos mediastínicos aumentados de tamaño. Esqueleto torácico sin lesiones traumáticas ni infiltrativas evidentes. Prótesis humeral izquierda.
Impresión diagnóstica: Pequeños nódulos pulmonares sin cambios significativos respecto a examen anterior.